Tomografía computada de tórax

Hallazgos:
Árbol tráqueo-bronquial principal permeable. Grandes vasos mediastínicos de trayecto y calibre normal. Aorta ascendente 25mm, descendente 22 mm y tronco arteria pulmonar 25mm. Pulmones bien insuflados, sin imágenes de condensación ni nódulos. No se observa derrame pleural. No se observa linfonodos mediastínicos ni axilares aumentados de tamaño. Corazón de tamaño normal.

Impresión:
Examen sin hallazgos patológicos.